Informe de TC de tórax
ANTECEDENTE CLINICO: LES grave, inmunosupresión. Bandas atelectásicas en la base del pulmón derecho asociado a ascenso de la cúpula frénica derecha. También se observa tenue densidad en el lóbulo medio, segmento lateral. Dichas opacidades ya eran visibles en radiografías de tórax portátiles desde el 27 de Enero. En el segmento ápico posterior del lóbulo superior izquierdo se identifica dilatación focal de bronquios y engrosamiento de sus paredes, algunas de ellas con impactación mucosa de su lumen. En el parénquima adyacente se observa tenues densidades centro lobulillares con atenuación en vidrio esmerilado. Imágenes similares pero en menor cantidad, se observan en el segmento anterior del lóbulo superior izquierdo. No se observan derrame pleural. El árbol tráqueo bronquial principal se observa permeable. No se observa linfonodos mediastínicos aumentados de tamaño. Estructuras vasculares mediastínicas dentro de rangos normales. Cámaras cardiacas de tamaño normal. No se observa derrame pericárdico.
Impresión: Las opacidades basales pulmonares derechas posiblemente corresponden a fenómenos atelectásico secundario al ascenso diafragmático. Las densidades descritas en el lóbulo superior izquierdo son inespecíficas, pero compatibles con un cuadro infeccioso. Se sugiere descartar la posibilidad de tuberculosis considerando la localización de las alteraciones y los antecedentes clínicos.